TC de tórax

Descripción de hallazgos:
Tráquea y bronquios principales permeables. Parénquima pulmonar de volumen y arquitectura conservados. Atelectasia subsegmentaria en la língula y lóbulo inferior izquierdo. Gruesa banda parenquimatosa densa en segmento inferior de la língula. En el presente control no se demostró bullas subpleurales ni lesiones quísticas en parénquima pulmonar. Neumotórax izquierdo de leve cuantía, sin desplazamiento de estructuras mediastínicas. Leve derrame pleural izquierdo. Tubo de pleurostomía izquierdo con su extremo en el aspecto medio - anterior de la cavidad pleural izquierda. Corazón y vasos mediastínicos de calibre y configuración normales. No observo adenopatías hiliares o mediastínicas.

Impresión:
Leve hidroneumotórax izquierdo. Atelectasias basales a izquierda.